Antecedentes: Enfermedad pulmonar intersticial. No se cuenta con estudios previos.
Hallazgos: Tráquea y bronquios permeables. Extensa fibrosis pulmonar caracterizada por panal, bronquiectasias por tracción y retículo de predominio periférico, con patrón heterogéneo, compatible con neumonía intersticial usual. Algunas imágenes quísticas superiores, impresiona corresponder a enfisema. No se observan focos de condensación, nódulos o signos sugerentes de atrapamiento aéreo. Superficies pleurales normales. Aorta torácica de trayecto y calibre conservado. Arteria pulmonar de calibre límite normal, mide 30 mm. Corazón de tamaño normal. Linfonodos mediastínicos levemente aumentados de tamaño. Estructura ósea sin lesiones destructivas o infiltrativas. Quistes renales.
Impresión: Enfermedad pulmonar intersticial compatible con neumonía intersticial usual.